Informe de TC de tórax

Hallazgos:
Se logra adecuado contraste a nivel de arteria pulmonar y ramas segmentarias. Reflujo de contraste hacia vena cava inferior. No se observan defectos de llenado sugerentes de trombos hasta ramas segmentarias. Arteria pulmonar a nivel de la bifurcación de calibre aumentado hasta 34mm. Calcificaciones parietales extensas en aorta, coronarias y troncos supraaórticos. Cámaras ventriculares aumentadas de tamaño, con relación VD/VI menor a 1. Crecimiento biauricular con predominio de aurícula izquierda. Árbol tráqueo-bronquial principal permeable con presencia de secreciones en bronquio para el lóbulo inferior izquierdo. Pulmones bien insuflados, que mantienen patrón de atenuación en mosaico de perfusión a ambos lados sin imágenes de condensación . Se mantiene sin variaciones nódulo de aspecto cicatricial en el vértice del LSI . Bronquiolectasias por tracción en la periferia de ambos pulmones. Mínimo derrame pleural bilateral. No se observa linfonodos mediastínicos aumentados de tamaño.

Impresión:
Enfermedad pulmonar difusa con patrón en mosaico y de fibrosis . Ateromatosis calcica aórtica y coronaria. Cardiomegalia a expensas de ambas aurículas.